Hallazgos:
Árbol tráqueo-bronquial principal permeable. Grandes vasos mediastínicos de trayecto y calibre normal. Patrón reticular difuso, de localización periférica, asociado a elementos de fibrosis dados por bronquiolectasias y panalización, sin un claro predominio craneo-caudal. Bronquiectasias cilindricas leves en ambos lóbulos inferiores. Enfisema paraseptal de predominio en lóbulos superiores. No se observa derrame pleural. Adenopatía aortopulmonar de 11mm. Corazón de tamaño normal. Cambios degenerativos de la columna dorsal.

Impresión:
Enfermedad pulmonar difusa con patrón de Enfisema asociado a fibrosis. Adenopatía mediastínica.